HALLAZGOS:
Árbol traqueo-bronquial principal permeable. Engrosamiento difuso del intersticio intralobulillar con un patrón reticular de predominio en lóbulos inferiores asociada a la presencia de bronquioloectasias y bronquiectasias centrales por tracción y aumento de la densidad en vidrio esmerilado de distribución multifocal, con áreas de respeto de parénquima pulmonar. Se observan zonas con vidrio esmerilado, sin retículo que hacen sospechar cambios inflamatorios. Escasas imágenes de panalización. No se observan focos de condensación. Imagen nodular en el segmento apical del LSD de 3 mm de características indeterminadas, se identifican además otros tres nódulos uno de 5 mm en el segmento anterior del LSD, de 6 mm en el segmento medial del LM y de 4 mm en el segmento apico-posterior del LSI. Superficies pleurales y pericárdicas sin alteraciones. Grandes vasos mediastínicos de trayecto y calibre normales. Se observan linfonodos mediastínico aumentados de tamaño, de hasta 10 mm. Esqueleto torácico sin lesiones.

IMPRESIÓN:
Extensa enfermedad pulmonar intersticial fibrosa con patrón no característico de UIP. Se sugiere considerar causas secundarias. Los focos de vidrio esmerilado en áreas sin retículo hacen sospechar un componente inflamatorio en estas zonas. Nódulos pulmonares de características indeterminadas.